Informe de TC de tórax

Hallazgos:
Vía aérea principal permeable. Engrosamiento nodular e irregular de la tráquea, predominantemente de los dos tercios inferiores y de los bronquios fuentes, con calcificación, respetando la pared posterior. Parénquima pulmonar sin imágenes de condensación ni nódulos sospechosos. Corazón de tamaño normal. Pericardio sin alteraciones. Grandes vasos mediastínicos sin alteraciones. Como variante anatómica se aprecia origen de la arteria vertebral izquierda desde el arco aórtico. No se observa linfonodos mediastínicos aumentados de tamaño. No se aprecia lesiones óseas traumáticas. Lesión lítica adyacente a la plataforma superior de leve del cuerpo vertebral de T6, impresiona corresponder a un nódulo de Schmorl. el tercio medio de la clavícula derecha se observa una pequeña lesión lítica de márgenes escleróticos, con una imagen nodular esclerótica en el centro, de aproximadamente 9 mm, de aspecto no agresivo, pudiera corresponder a un osteoma osteoide. Tiroides levemente aumentada de tamaño. Pequeña hernia diafragmática posterior izquierda con contenido adiposo.

Impresión diagnóstica:
Estudio sin evidencia de diseminación al tórax del primario conocido. Hallazgos compatibles con traqueobroncopatía osteocondroplástica.